TC de tórax
Descripción de hallazgos: Vía aérea principal permeable. No se observa focos de condensación. Muy tenues densidades periféricas en vidrio esmerilado y bandas subpleurales en los lóbulos superiores. Bandas atelectásicas bibasales. Quistes aéreos de pared fina de 17 mm en el segmento basal lateral del lóbulo inferior derecho, sin cambios y otro más pequeño en la língula. Pequeño nódulo sólido de 4 mm en el segmento basal lateral del lóbulo inferior derecho (165, serie 3), sin cambios. Grandes vasos mediastínicos permeables y de calibre normal. Calcificaciones parietales aórticas. Corazón de tamaño normal, no se observa derrame pericárdico. Pequeña hernia hiatal por deslizamiento. No se observa derrame pleural ni adenopatías. Sin lesiones óseas de carácter agresivo.
Impresión: Cambios de aspecto residual de neumonía viral en los lóbulos superiores. Ateromatosis aórtica. Pequeña hernia hiatal.